HALLAZGOS: Vía aérea central permeable. Parénquima pulmonar poco insuflados, presentando opacidades hipo ventilatorias basal posterior bilateral, que se revierte al adquirir en prono. No observo nódulos pulmonares sospechosos, imágenes de condensación, ni signos de compromiso pulmonar intersticial. Nódulo aplanado en el segmento inferior de la língula (imagen 62) de 4 mm, de aspecto benigno y sin cambios. No hay derrame pleural ni pericárdico. No hay adenopatías mediastínicas. Corazón y vasos mediastínicos de calibre y trayecto normal, calcificación ateromatosa moderada de aorta torácica. No se evidencia lesión ósea
IMPRESIÓN: Sin evidencia de diseminación torácica. Ateromatosis aórtica y coronaria.